TC DE TÓRAX
DESCRIPCIÓN DE HALLAZGOS: Árbol tráqueo-bronquial principal permeable. Pulmones sin imágenes de condensación. Nódulo de 3 mm en el segmento basal anterior del lóbulo inferior derecho, sin cambios (imagen 201). No han aparecido otros nódulos pulmonares. Banda parenquimatosa de aspecto residual en el lóbulo medio. Superficies pleurales y pericardio sin alteraciones. Corazón de tamaño normal. Grandes vasos mediastínicos de calibre y trayecto normal. Placas de ateroma calcificadas aórticas y coronarias. No se observa linfonodos mediastínicos aumentados de tamaño. Nódulo tiroideo izquierdo de 22 mm. Sin cambios respecto a estudio previo. Esqueleto torácico sin lesiones traumáticas o infiltrativas evidentes. Leve disminución de altura de la plataforma superior de L2.
IMPRESIÓN: Pequeño nódulo pulmonar derecho sin cambios respecto a estudio anterior. Nódulo tiroideo izquierdo sin variaciones. Aterosclerosis aórtica y coronaria.